Tomografía computada de tórax

Hallazgos:
Examen técnicamente adecuado, con buena opacificación de la arteria pulmonar y sus ramas. No se observan defectos de llene en el árbol arterial pulmonar compatibles con trombos. Tronco de la arteria pulmonar de 20 mm de diámetro. Cámaras cardiacas de tamaño conservado, con relación VD/VI < 1. Grandes vasos mediastínicos sin alteraciones. Linfonodos mediastínicos levemente aumentados de tamaño, subcarinal, paratraqueal inferior derecho e hiliar derecho, de hasta 16 mm subcarnal. Superficies pleurales y pericardio sin alteraciones. Árbol traqueo-bronquial principal permeable. Pulmones hipo insuflados, sin imágenes de condensación ni nódulos. Se observan opacidades posteriores con aspecto hipoventilatorias. Esqueleto torácico sin lesiones. Lesión hipodensa renal izquierda de 50 mm, con aspecto de quiste.

Impresión:
Examen sin evidencias de tromboembolismo pulmonar. Adenopatías mediastínicas e hiliar derecha, inespecíficas.